Tomografía computada de tórax

Hallazgos:
Vía aérea principal permeable. Engrosamiento difuso de las paredes bronquiales. Bronquiectasias cilíndricas y varicosas en ambos lóbulos superiores y en segmentos superiores de ambos lóbulos inferiores. Numerosas densidades centrolobulillares por impactación mucosa y focos de condensación bilaterales que han variado de ubicación con respecto a examen previo. No se observa derrame pleural ni pericárdico. Corazón de tamaño normal. Calcificación de válvula aórtica y vasos coronarios. Calcificacion en miocardio adelgazado en pared inferolateral basal. Grandes vasos mediastínicos de calibre normal. Ateromatosis aórtica, de sus ramas viscerales y de vasos supraaórticos. Linfonodos mediastinicos sin cambios. Esqueleto torácico sin lesiones óseas infiltrativas. Fractura antigua del aspecto anterior del 2° arco costal izquierdo. Pequeño granuloma calcificado en el lóbulo hepático izquierdo. Colecistolitiasis de 2 mm.

Impresión diagnóstica:
Ateromatosis aortocoronaria, de vasos supraaórticos y de ramas viscerales. Secuela de infarto miocárdico basal posterolateral.